DESCRIPCIÓN DE HALLAZGOS: Las opacidades pulmonares superiores han aumentado en extensión y actualmente corresponden principalmente a extenso vidrio esmerilado que ocupa la regiones medias y superiores. Persiste engrosamiento bronquial y ocupación parcial por secreciones. Enfisema pulmonar de predominio paraseptal. Ha aumentado levemente el derrame pleural bilateral. Persiste la atelectasia en los lóbulos inferiores asociado al derrame. Grandes vasos y corazón sin cambios. Linfonodos mediastínicos e hiliar derecho levemente aumentados de tamaño, también sin variaciones. Estructura ósea sin lesiones destructivas. Aumento difuso de la densidad.
IMPRESIÓN: Aumento del compromiso parenquimatoso superior bilateral, con mayor extensión y evolución a vidrio esmerilado, de aspecto inflamatorio. Leve aumento del derrame pleural bilateral. Atelectasia pasiva de los lóbulos inferiores. Resto del estudio sin variaciones.